Hallazgos: Aorta torácica de calibre conservado, sin imágenes parietales hiperdensas ni flap de disección. Orígenes de los troncos supraaórticos, tronco celíaco, arteria mesentérica superior y arterias renales permeables. Tronco de la arteria pulmonar de calibre conservado, sin imágenes de trombos en ramas principales. Cámaras cardíacas de tamaño normal, con discreto aumento de grosor de las paredes del VI. No se observa derrame pericárdico. Linfonodos mediastínicos de morfología normal. No se observa derrame pleural. Vía aérea principal permeable. No se observa focos de condensación ni nódulos pulmonares sospechosos. Esqueleto torácico sin lesiones destructivas.
Impresión: AngioTC de tórax sin hallazgos significativos.